Informe de TC de tórax
Hallazgos: Artefacto de movimiento respiratorio, lo que degrada la calidad de la imagen. Vía aérea principal permeable. No se observa focos de condensación. Algunos nódulos pulmonares bilaterales, el mayor de 6 mm, en segmento posterior de lóbulo superior derecho. Atelectasias subsegmentarias en língula y lóbulos inferiores. No se observa derrame pleural. Grandes vasos mediastínicos de calibre conservado. Corazón de tamaño normal. Linfonodos mediastínicos de tamaño normal.
Impresión: Nódulos pulmonares bilaterales de naturaleza indeterminada.